INFORME DE TC DE TÓRAX
ANTECEDENTES CLÍNICOS: Obs neoplasia oculta. Infarto temporooccipital izquierdo.
HALLAZGOS: Tráquea y bronquios permeables. Engrosamiento de paredes bronquiales. Enfisema pulmonar centrolobulillar y paraseptal moderado, mayor en las regiones superiores. No se observan focos de condensación o nódulos sospechosos. Superficies pleurales normales. Aorta torácica y arteria pulmonar de calibre conservado. Placas de ateroma en la pared aórtica y troncos supraaórticos. Corazón de tamaño normal. Linfonodos hiliares y mediastínicos sin alteraciones. Pequeña hernia hiatal. Estructura ósea sin lesiones.
IMPRESIÓN DIAGNÓSTICA: Sin hallazgos sugerentes de neoplasia en el tórax. Enfisema pulmonar.